HALLAZGOS: Traquea y bronquios principales permeables y de calibre normal. En el parénquima pulmonar no se observan focos de condensación ni nódulos. En el lóbulo inferior derecho se observa una formación quística, sin cambios al comparar con estudio anterior. Superficies pleurales normales, sin derrame. Grandes vasos de configuración y calibre conservado. Calcificaciones parietales aórticas. Cambios post quirúrgicos en la válvula aórtica. No se observa derrame pericárdico. Linfonodos hiliares y mediastínicos de tamaño normal. Glándulas suprarrenales normales. Suturas metálicas esternales sin signos de fractura.
IMPRESIÓN DIAGNÓSTICA: Examen sin hallazgos sugerentes de diseminación secundaria intratorácica.